TC DE TÓRAX

DESCRIPCIÓN DE HALLAZGOS:
Vía aérea principal permeable. Tubo traqueal con extremo distal a 13 mm de la carina. Han reaparecido los focos de condensación peribroncovasculares bilaterales descritos en estudio del 16 de mayo, con similar predominio y de características, pero con mayor extensión. Leve engrosamiento de los septos interlobulillares de predominio apical bilateral Similar cuantía del derrame pleural respecto estudio del 19 de mayo, de leve cuantía a izquierda y moderado derecha. Grandes vasos mediastínicos de trayecto y calibre conservado. Corazón de tamaño aumentadol, con mínimo derrame pericárdico. Linfonodos mediastínicos prominentes. Fractura conocida del segundo arco costal anterior derecho.

IMPRESIÓN DIAGNÓSTICA:
Focos de condensación y vidrio esmerilado multifocales, de mayor extensión que estudio previo asociado a engrosamiento de los septos interlobulillares que pueden corresponder a un EPA Aumento del derrame pleural, actualmente bilateral. Derrame pericárdico laminar.cardiacas Aumento de tamaño de cavidades